Tomografía computada de tórax

Descripción de hallazgos:
Vía aérea principal permeable. No se observa focos de condensación ni nódulos pulmonares. Vidrio esmerilado que compromete el lóbulo superior derecho, principalmente la periferia. No se observa derrame pleural. Grandes vasos mediastínicos permeables y de calibre normal. Corazón de tamaño normal. Moderado derrame pericárdico. No se identifican adenopatías según criterio de tamaño. Sin lesiones óseas de carácter agresivo.

Impresión:
Vidrio esmerilado del lóbulo superior derecho, que puede ser de origen inflamatorio o corresponder a hemorragia alveolar. Moderado derrame pericárdico.